Informe de TC de tórax

Descripción de hallazgos:
Tráquea y bronquios permeables. Leve dilatación cilíndrica bronquial basal bilateral. No se observan focos de condensación ni nódulos sospechosos. Mínimos cambios fibrosos anteriores en el lóbulo superior derecho. En ambas bases pulmonares se observan opacidades lineales y nódulos que algunos de los cuales se observan densos y calcificados y que siguen el trayecto de los septos interlobulillares o de la superficie pleural, asimétricos, principalmente distribuidos en los lóbulos inferiores. No se observa derrame pleural. Grandes del mediastino de trayecto y calibre conservado. Corazón de tamaño normal. Linfonodos hiliares y mediastínicos sin alteraciones. Ateroesclerosis aórtica y coronaria.

Impresión diagnóstica:
Leves bronquiectasias cilíndricas basales. Pequeños nódulos pulmonares basales bilaterales con aspecto de una osificación pulmonar dendriforme. Ateroesclerosis aórtica y coronaria.